TC DE TÓRAX

HALLAZGOS:
Tubo de traquostomìa bien posicionado, a 51 mm de la carina. Tráquea y bronquios principales permeables, de calibre normal. Persiste el engrosamiento bronquial derecho, con algunas secreciones bronquiales en LID. Disminución de tamaño de los focos de condensación de los lóbulos superior derecho, medio, língula e inferior izquierdo, con similar tamaño y cantidad de las excavaciones. Menor tamaño de focos de condensación-atelectasia del lóbulo inferior derecho. Persistencia de los focos nodulares de condensación pero de menor tamaño, ubicados predominantemente en el lóbulos medio, inferior derecho, inferior izquierdo y língula. Excavación de un pequeño foco nodular periférico apicoposterior del lóbulo superior izquierdo. No observo nuevas opacidades pulmonares. Disminución del derrame pleural derecho, actualmente leve. Resolución del derrame laminar izquierdo. No se observa linfonodos mediastínicos mayores de 10 mm. Corazón de tamaño normal. Sin derrame pericárdico. Persiste la dilatación del tronco de la arteria pulmonar, de 34 mm. Ateromatosis aortocoronaria. Esqueleto torácico sin lesiones agresivas. Sonda enteral con extremo distal infradiafragmático. Catéter venoso central derecho con extremo distal en vena cava superior.

IMPRESIÓN:
Disminución de tamaño de las condensaciones bilaterales, no observo nuevas opacidades pulmonares. Persiste la lesiones pulmonares cavitarias, la mayor tamaño en vértice derecho, excavación de pequeño foco del LSI. Derrame pleural derecho leve, de menor cuantía. Signos de hipertensión pulmonar.